TC DE TÓRAX
DESCRIPCIÓN DE HALLAZGOS: Arbol traqueal bronquial principal permeable. No se observa imágenes de condensación. Bandas atelectásicas subsegmentarias bibasales. No se observan linfonodos mediastínicos aumentados de tamaño. Corazón de tamaño normal. Mínimo derrame pericárdico. Grandes vasos mediastínicos de trayecto y calibre normales. Calcificaciones parietales aórticas, en troncos supraaórticos y en arterias coronarias. Derrame pleural laminar izquierdo. Fracturas costales bilaterales de aspecto antiguo. Pequeñas hernias diafragmáticas posteriores con contenido adiposo.
IMPRESIÓN: Examen sin evidencias de diseminación torácica. Mínimo derrame pericárdico. Ateromatosis aortocoronaria y de troncos supraaórticos.